Tomografía computada de tórax

Hallazgos:
Vía aérea principal permeable. Condensación - Atelectasia lobar inferior derecha asociada a broncograma aéreo. Se identifica otro similar que compromete parcialmente el segmento basal posterior y lateral del lóbulo inferior izquierdo. Nódulo en lóbulo medio de 5 mm. No se observa derrame pleural. Corazón de tamaño normal. No se observa derrame pericárdico. Ateromatosis cálcica coronaria. Aorta y vasos supraaórticos permeables y de calibre normal. dilatación del tronco principal arteria pulmonar de hasta 32 mm. Adenopatía hiliar derecha de hasta 15 mm en su eje menor. Fracturas costales antiguas consolidadas del tercer, cuarto y quinto arcos costales anterolaterales izquierdos Nódulo tiroideo izquierdo calcificado. Tubo traqueal con extremo distal a 25 mm de la carina.

Impresión:
Condensación lobar inferior derecha y subsegmentaria basal posterior y lateral del lóbulo inferior derecho, de aspecto inflamatorio infeccioso, considerar neumonía aspirativa. Nódulo en lóbulo medio, indeterminado. Adenopatía hiliar derecha, inespecífica. Dilatación del tronco principal de arteria pulmonar. Ateromatosis calcificada coronaria. Fracturas costales antiguas izquierdas. Nódulo tiroideo izquierdo calcificado.